HALLAZGOS: Adecuado contraste de la arteria pulmonar. Ha disminuido de tamaño el trombo de la rama pulmonar principal derecha. No se observa otros trombos. Las ramas arteriales pulmonares para el lóbulo inferior derecho son pequeñas, lo que puede ser secuelar de tromboembolismo antiguo. Tronco de la arteria pulmonar de calibre normal. Corazón de tamaño conservado, con adecuada relación entre las cámaras. Extensas calcificaciones del anillo mitral y aumento de grosor de la pared del VI. No se observa derrame pericárdico. Aorta torácica de calibre normal, con calcificaciones parietales, así como en los troncos supraaórticos. No se observa derrame pleural. Sonda enteral avanzada abdomen. Vía aérea principal permeable. Enfermedad pulmonar difusa fibrosante caracterizada por bronquiolectasias y bronquiectasias por tracción y algunas opacidades retractiles periféricas, de predominio basal, de distribución homogénea en las zonas de mayor fibrosis, asociada a patrón en mosaico, de predominio superior y algunas condensaciones periféricas especialmente en el lóbulo inferior derecho. el compromiso fibroso muestra progresión respecto de tomografía de 2010. No se identifica nódulos sospechosos. Acuñamiento de cuerpo vertebral D5. Alambres de esternotomía continuos.
IMPRESIÓN: Disminución de tamaño del trombo de la arteria pulmonar principal derecha. Enfermedad pulmonar difusa fibrosante, con características de NSIP fibrosa. Los focos de condensación, pueden corresponder a áreas de neumonía organizada asociada. Ateromatosis aórtica. Hipertrofia ventricular izquierda. Acuñamiento de T5.